HALLAZGOS: Vía aérea principal permeable, con secreciones traqueales. Leve engrosamiento bronquial bilateral. No se observan focos de condensación ni nódulos sospechosos. Leve enfisema paraseptal apical y trazas de centroacinar. Densidades reticulares y bronquiolectasias hacia el aspecto medial del lóbulo inferior derecho adyacentes a los cambios degenerativos osteofíticos de la columna dorsal, que implican fenómenos fibróticos pulmonares asociados, sin traducción patológica significativa. No se identifica derrame pleural ni pericárdico. Corazón de tamaño normal. Calcificaciones en el plano valvular aórtico. Tronco de la arteria pulmonar de 29 mm, con relación arteria pulmonar / aorta < 1. Restantes grandes vasos mediastínicos de calibre normal. Mínima calcificación en subclavia derecha. No se observan adenopatías mediastínicas, hiliares ni axilares. No se identifican lesiones óseas de aspecto agresivo en esqueleto torácico. Espondilosis y osteocondrosis de la columna dorsal, mayores entre T6 - T11.
IMPRESIÓN: Examen sin evidencia de diseminación torácica de primario conocido. Leve ateromatosis cálcica aórtica y de vasos supraaórticos. Leve enfisema pulmonar.